TC de tórax

Hallazgos:
Arteria pulmonar bien contrastada, sin defectos de llene endoluminal, de calibre normal a nivel de su tronco. Corazón de tamaño normal. Relación ventrículo derecho - ventrículo izquierdo menor a 1. Vasos supraaórticos de disposición y calibre normal. Se observan algunas placas de ateroma mixtas en la aorta descendente que no generan estenosis significativas. No se identifican linfonodos mediastínicos mayores a 10 mm. Pulmones adecuadamente expandidos, con algunas finas bandas atelectásicas bibasales, mayor a izquierda. No se observan signos de neumotórax ni imágenes sugerentes de condensaciones ni nódulos. Quistes de aspecto simple hepáticos y en el riñón izquierdo.

Impresión:
Examen negativo para TEP Leve ateromatosis aórtica.